HALLAZGOS: Nódulo de 2 mm. en el segmento ápico posterior del lóbulo superior derecho. Nódulo de 3 mm. en el segmento lateral del lóbulo medio. No se observan otros nódulos. Leve enfisema centrolobulillar y paraseptal, asociado a bulas. No se observan focos de condensación ni signos de compromiso intersticial. Superficies pleurales normales. Ateromatosis aórtica y de arterias coronarias. Oclusión en el origen de la arteria subclavia izquierda con circulación a través de la vertebral de este mismo lado. Corazón de tamaño conservado. No se observan linfonodos hiliares o mediastínicos aumentados de tamaño. Glándulas suprarrenales normales.
IMPRESIÓN: Pequeños nódulos pulmonares derechos de aspecto tomográfico indeterminado. Enfisema pulmonar. Ateromatosis aórtica y de arterias coronarias. Oclusión de arteria subclavia izquierda.